TC de tórax

Antecedentes:
Tumor maligno de la mama. Se cuenta con examen de 1017 para comparar.

Hallazgos:
Vía aérea principal permeable. No se observa focos de condensación ni nódulos pulmonares. No se observa derrame pleural. Pequeño engrosamiento pleural basal posterior en el lóbulo inferior izquierdo de 3 mm de espesor. Grandes vasos mediastínicos permeables y de calibre normal. Corazón de tamaño conservado, sin derrame pericárdico. Han aparecido grandes adenopatías axilares derechas, de hasta 24 mm. No se observa adenopatías mediastínicas. Linfonodos de hasta 4 mm en cadena mamaria interna izquierda. Masa de partes blandas que determina osteólisis del manubrio y cuerpo esternal, con extensión al plano muscular preesternal, a las articulaciones externo claviculares y a los primeros cartílagos costales, mide aproximadamente 74 x 41 x 92 mm Nódulos sólidos vascularizados en la unión de cuadrantes internos y en el plano dermo-epidérmico de la mama izquierda de hasta 17 mm, asociados a leve retracción y engrosamiento del plano cutáneo.

Impresión:
Extensa masa de partes blandas infiltrativa esternal, con extensión al plano muscular, articulaciones externo claviculares y 1ros cartílagos costales, nódulos mamarios izquierdos y adenopatías axilares derechas, de aspecto neoplásico. Pequeño engrosamiento pleural en el lóbulo inferior izquierdo, inespecífico.